Antecedentes clínicos:
Control de nódulos pulmonares.

Descripción de hallazgos:
Tráquea y bronquios permeables. Pequeños nódulos pulmonares de 3 mm y menos, sin cambios al comparar con estudios previos, dos de ellos a derecha (imagen 208 y 168) y otros dos a izquierda imagen (122 y 82). Se hecho visible una tenue opacidad en vidrio esmerilado en el lóbulo inferior derecho (imagen 190) que no estaba presente previamente. Aorta torácica y arteria pulmonar de calibre conservado. Placas de calcio en arterias coronarias. Corazón de tamaño normal. No se observan adenopatías hiliares o mediastínicas. Estructura ósea sin lesiones destructivas o infiltrativas.

Impresión:
Pequeños nódulos pulmonares sin cambios en los controles. Pequeña opacidad vidrio esmerilado en el lóbulo inferior derecho, posiblemente inflamatoria. Aterosclerosis coronaria.